Informe de TC de tórax

Hallazgos:
Examen técnicamente adecuado, con buena opacificación de la arteria pulmonar y sus ramas. No se observan defectos de llene en el árbol arterial pulmonar compatibles con trombos. Tronco de la arteria pulmonar de 29 mm de diámetro. Se observa drenaje venoso anómalo, con drenaje de la vena pulmonar superior izquierda hacia la vena subclavia ipsilateral. Aumento de tamaño de la aurícula derecha, el resto de las cámaras cardíacas impresionan de tamaño normal, con relación VD/VI < 1. Grandes vasos mediastínicos sin alteraciones. Linfonodo hiliar izquierdo de hasta 13 mm. Superficies pleurales y pericardio sin alteraciones. Árbol traqueo-bronquial principal permeable. Pulmones poco insuflados, sin imágenes de condensación ni nódulos. Bandas atelectásicas subsegmentarias. Los lóbulos. Leve enfisema paraseptal y centroacinar. Vidrio esmerilado difuso que podría estar en contexto de hipoinsuflación. Esqueleto torácico sin lesiones óseas de aspecto agresivo.

Impresión diagnóstica:
Examen sin evidencias de tromboembolismo pulmonar. Drenaje venoso anómalo según lo descrito. Dilatación auricular derecha. Adenopatía hiliar izquierda. Enfisema pulmonar.